Descripción de hallazgos: Árbol tráqueo-bronquial principal permeable. No se observan imágenes de condensación. El nódulo del segmento anterior del LSI (imagen 59) que en el examen previo media 14mm ahora mide 16mm y han aumentado en número y tamaño los nódulos de disposición broncovascular en este lóbulo. Nódulo del segmento lingular inferior (imagen 83) mide 7mm, presenta broncograma aéreo, sin cambio de tamaño en comparación al examen previo. Dos de los nódulos del segmento anteromedial del lóbulo inferior izquierdo (imágenes 109 y 115) no han cambiado de tamaño y uno de ellos (imagen 103) ha aumentado de tamaño y mide 26mm. No se observa derrame pleural. Grandes vasos mediastínicos de trayecto y calibre normales. El tronco de la arteria pulmonar mide 26 mm. Corazón de tamaño normal. Conglomerado de adenopatías subaorticas y paraaorticas de 24 mm en su diámetro menor, que no estaban presentes en examen previo. Conglomerado de adenopatías hiliares izquierdas de 13 mm en su diámetro menor y otro conglomerado interlobar izquierdo de similar tamaño a examen previo, pero con mayor compresión del bronquio segmentario anterior del LSI. Esqueleto toráxico sin lesiones óseas destructivas.
Impresión: Control de neoplasia diseminada, con signos de progresión, los nódulos pulmonares izquierdos han aumentado en número y algunos en tamaño, y se ha agregado un conglomerado de adenopatías mediastínicas. Conglomerado de adenopatías hiliares e interlobares izquierdas similares a examen previo.